TOMOGRAFÍA COMPUTADA DE TÓRAX
DESCRIPCIÓN DE HALLAZGOS: Se obtiene contraste adecuado de la arteria pulmonar y sus ramas. El tronco de la arteria pulmonar se observa discretamente dilatado. No se observa defectos de llene sugerentes de trombo hasta ramas segmentarias. No se observa dilatación de arterias bronquiales. Derrame pleural izquierdo de moderada cuantía. No se observa focos de condensación pulmonar. Pequeña bula en el lóbulo superior izquierdo. Discreta dilatación de cámaras cardíacas derechas. No se observa derrame pericárdico.
IMPRESIÓN DIAGNÓSTICA: Examen sin evidencias de TEP crónico. Dilatación de la arteria pulmonar compatible con hipertensión pulmonar.